Hallazgos: Arbol tráqueo-bronquial principal permeable. Grandes vasos mediastínicos de trayecto y calibre normal. Pulmones bien insuflados, sin imágenes de condensación Se identifica los siguientes nódulos pulmonares (se adjuntan medidas de ellos en control previo) 2012 2013 SEGMENTO APICAL LSD 3 mm 9 mm 3 mm 17 mm 12 mm 16 mm LSI subpleural LID segm superior LID segm basal anterior LID segm basal posterior LII segm basal lateral LII segm superior 6 mm 1 mm 9 mm 2 mm 4 mm 8 mm no presente no presente 6 mm 2 mm 17 mm 4 mm 6 mm 11mm 9 mm 3 mm Cambios quirúrgicos en el lóbulo superior izquierdo. No se observa derrame pleural. No se observa linfonodos mediastínicos aumentados de tamaño. Corazón de tamaño normal. Nódulo tiroideo derecho hipodenso de 5 mm.
Impresión: Aumento de tamaño de los nódulos pulmonares y aparición de nódulos en lóbulo inferior izquierdo. Nódulo tiroideo derecho.